Tomografía computada de tórax

Hallazgos:
Focos de engrosamiento pleuropulmonar bilaterales de distribución predominante en lóbulos superiores, asociadas a bronquiolectasias por tracción y algunas bronquiectasias centrales. En los lóbulos inferiores se observa densidades reticulares periféricas de distribución no segmentaria con bronquiolectasias por tracción. No se observa panal. Tráquea y bronquios principales permeables. Aorta de trayecto y calibre normales. Numerosos placas calcificadas en las paredes aórticas. Extensa calcificaciones en arterias coronarias. Pericardio fino. No se observa derrame pleural. Aerobilia.

Impresión diagnóstica:
Hallazgos compatibles con fibroelastosis pleuropulmonar, asociada a enfermedad pulmonar intersticial fibrosante con patrón probable UIP.